HALLAZGOS:
Tráquea y bronquios principales permeables. En el parénquima pulmonar se observa una lesión quística aislada de 11 mm en el lóbulo inferior izquierdo. En el segmento lateral del lóbulo inferior derecho se observa un nódulo de 2 - 3 m, probablemente un hallazgo benigno. Superficies pleurales normales. Grandes vasos de calibre y configuración normal. Corazón de tamaño conservado. Linfonodos mediastínicos sin alteración.

IMPRESIÓN DIAGNÓSTICA:
Lesión quística aislada en el lóbulo inferior izquierdo, inespecífica. Pequeño nódulo pulmonar derecho de aspecto tomográfico indeterminado, mas probablemente un hallazgo benigno.